Tomografía computada de tórax
Descripción de hallazgos: Examen técnicamente adecuado, con buena opacificación de la arteria pulmonar y sus ramas. Defecto de llene central en la rama para el segmento lateral del lóbulo inferior izquierdo, compatible con tromboembolismo pulmonar agudo segmentario. Tronco de la arteria pulmonar de calibre normal, mide 24 mm de diámetro. Aumento de tamaño del ventrículo izquierdo, con relación VD/VI < 1. Ateromatosis cálcica de arterias coronarias. No se observa derrame pericárdico. Grandes vasos mediastínicos sin alteraciones. Ateromatosis aórtica. Árbol traqueo-bronquial principal permeable. Pulmones adecuadamente insuflados, sin imágenes de condensación ni nódulos sospechosos. Imagen quística de 21 mm con algunos tabiques, en la región medial del segmento basal posterior del lóbulo inferior derecho. Atelectasias subsegmentarias basales derechas. Derrame pleural izquierdo laminar. No se observan linfonodos mediastínicos aumentados de tamaño. Esqueleto torácico sin lesiones traumáticas ni infiltrativas evidentes. cambios degenerativos de la columna dorsal. Incidentalmente se identifica imagen hipodensa de 23 mm de aspecto quístico en el segmento III del hígado.
Impresión: Tromboembolismo pulmonar agudo, segmentario izquierdo, sin signos de sobrecarga ventricular derecha. Quiste pulmonar derecho, inespecífico. Derrame pleural izquierdo laminar. Ateromatosis aórtica y de arterias coronarias. Quiste hepático. Nota: Se avisa el diagnóstico a enfermera encargada en servicio de cirugía [NOMBRE].